TC DE TÓRAX
HALLAZGOS: Arbol tráqueo bronquial principal permeable. En el parénquima pulmonar se confirma compromiso difuso caracterizado por extenso engrosamiento liso de los septos interlobulillares, y del intersticio peribronco vascular, de distribución bilateral simétrica y mayor hacia los lóbulos inferiores. Elementos hiperdensos de Pleurodesis en ambas cavidades pleurales las cuales muestran leve a moderado derrame asociado. Hay un extenso edema que compromete el tejido adiposo celular subcutáneo y mediastínico. Moderado derrame pericárdico. Los cortes que incluyen hemiabdomen superior demuestra ascitis de moderada cuantía. Corazón y grandes vasos mediastínicos de calibre y trayecto normal.